Tomografía computada de tórax
Antecedente clínico: CA testicular (seminoma) operado más quimioterapia Tráquea y bronquios principales permeables. Densidades en vidrio esmerilado centrolobulillares de distribución predominante en lóbulos superiores, asociadas a algunas imágenes de enfisema centrolobulillar y paraseptal. Han disminuido con respecto a examen previo Pequeños nódulo de 3 mm en el segmento anterior de lóbulo superior derecho (imagen 116 y 138), sin cambios. Pequeños nódulos adosado a la superficie de la cisura pleural menor, con aspecto de linfonodos intrapulmonares, sin cambios. Se han hecho evidentes tenues densidades lineales subpleurales en ambos lóbulos inferiores más marcadas a derecha, que no desaparecen en decúbito prono. Fina banda atelectásica lingular inferior Estructuras vasculares mediastínicas de trayecto y calibre normales. No se observa linfonodos mediastínicos aumentados de tamaño. Corazón de tamaño normal. Pericardio fino. No se observa derrame pleural.
Impresión: Enfisema leve. Densidades centrolobulillares compatibles con bronquitis respiratoria asociada a hábito tabáquico. Han disminuido con respecto a examen previo. Pequeños nódulos pulmonares inespecíficos, estables en tamaño. Las densidades subpleurales de los lóbulos inferiores pueden corresponder a manifestación incipiente de fibrosis cortical ¿tabaco? ¿Toxicidad por drogas ?